Hallazgos: Árbol traqueo-bronquial principal permeable. Se observan opacidades en vidrio esmerilado difusas en los lobulos superiores, asociado a engrosamiento bronquial principalmente en LSD, compatible con compromiso inflamatorio. No se observa condensacion ni nódulos sospechosos. Superficies pleurales y pericardio sin alteraciones. Corazón de tamaño normal. Tronco de la arteria pulmonar diametro límite alto, mide 30 mm de diametro. Grandes vasos mediastínicos de trayecto y calibre normales. No se observan linfonodos mediastínicos aumentados de tamaño. Esqueleto torácico sin lesiones traumáticas ni infiltrativas evidentes.
Impresión: Tenues opacidades en vidrio esmerilado en lobulos superiores asociados a engrosamiento bronquial, compatible con compromiso inflamatorio.